HALLAZGOS:
Vía aérea principal permeable. No se observa focos de condensación. Tenues opacidades en vidrio esmerilado bibasales de aspecto atelectásico. No se observa derrame pleural ni neumotórax. Moderado enfisema paraseptal y centrolobulillar bilateral, con algunas bulas de hasta 19 mm en el lóbulo superior izquierdo. No se observa nódulos pulmonares sospechosos. Grandes vasos mediastínicos de trayecto y calibre conservados. Corazón de tamaño normal. Calcificaciones en arterias coronarias. Linfonodos mediastínicos de tamaño normal. En ventana ósea no se observa lesiones óseas traumáticas ni destructivas.

IMPRESIÓN:
Moderado enfisema pulmonar. Ateromatosis coronaria.